Informe de TC de tórax

Hallazgos:
Vía aérea principal permeable. Pulmones poco insuflados. Múltiples focos de vidrio esmerilado y condensación en todo los lóbulos pulmonares de predominio inferior, algunos con patrón peri lobulillar Bandas atelectásicas subsegmentarias en ambos lóbulos superiores e inferiores. No identifico derrame pleural ni neumotórax. Corazón de tamaño normales, sin derrame pericárdico. Grandes vasos mediastínicos de trayecto calibre normal. Ateromatosis cálcica de la aorta. Adenopatías paratraqueales derechas de hasta 10 mm. Fracturas antiguas de arcos costales anteriores bilaterales. Riñón izquierdo con disminución de grosor del parénquima con dos pequeños cálculos de hasta 2 mm, no obstructivos.

Impresión:
Neumonía multifocal con patrón sugerente de COVID-19. Adenopatía paratraqueal derechas. Ateromatosis aórtica. Signos de nefropatía crónica izquierda. Nefrolitiasis izquierda no obstructiva.